Tomografía computada de tórax

Descripción de hallazgos:
Tráquea y bronquios principales permeables. Nódulo subsólido de 4 mm y otro sólido de 2 mm, en segmento anterior del LSD. No se observan otros nódulos. No se observan focos de condensación. Corazón de tamaño normal. Grandes vasos mediastínicos de trayecto y calibre normal. No se observa derrame pleural ni pericárdico. No se observa linfonodos mediastínicos, hiliares ni parietales aumentados de tamaño. Signos de espondilosis dorsal.

Impresión:
Nódulos pulmonares de naturaleza indeterminada, sin cambios respecto a examen previo.